Informe de TC de tórax

Descripción de hallazgos:
Árbol traqueo bronquial principal permeable, sin defectos de llene endoluminales ni áreas de engrosamiento parietal evidentes. Pulmones adecuadamente insuflados. No se observan focos de condensación pulmonar. Existe un pequeño nódulo pulmonar de 3mm en el lóbulo medio. No hay evidencia de derrame pleural ni neumotórax. Los vasos mediastínicos principales de configuración y calibre normales, destaca leve mayor calibre de las arterias pulmonares en forma difusa. No se observan linfonodos mediastínicos aumentados de tamaño. Corazón de tamaño normal, sin signos de derrame pericárdico. Lesión lítica, expansiva, en el arco posterior de la séptima costilla, de límites poco precisos y algunas áreas escleróticas, asociada a fractura en su margen medial.

Impresión diagnóstica:
Pequeño nódulo pulmonar, de 3mm en el lóbulo medio, de origen indeterminado. Lesión ósea de la séptima costilla derecha según lo descrito, de naturaleza indeterminada.